TC de tórax

Hallazgos:
Cánula de traqueostomía bien situado. Ha disminuido el derrame pleural derecho y atelectasia en el lóbulo inferior derecho. El derrame izquierdo y atelectasia del lóbulo inferior sin cambios. Persisten los nódulos pulmonares bilaterales descritos previamente. No se han agregado otros nódulos ni focos de condensación. Grandes vasos y corazón sin cambios. Vía venosas insinuadas en la aurícula derecha. No se observan colecciones o gas en el mediastino. Sonda enteral avanzada abdomen. La pared esofágica de grosor y morfología conservada. No se observan adenopatías mediastínicas o hiliares. Linfonodos periesofágico prominente, menor de 10 mm. Estructura ósea sin lesiones destructivas o infiltrativas. Fracturas costales derechas, con signos reparativos en evolución.

Impresión:
Sin evidencias de perforación esofágica. Leve derrame pleural izquierdo sin cambios significativos. Disminución de derrame pleural derecho y atelectasia basal. Resto del estudio sin cambios.